TC DE TÓRAX
DESCRIPCIÓN DE HALLAZGOS: Sospecha neumonía. Hallazgos. Tráquea y bronquios principales permeables. Aumento de grosor de las paredes bronquiales, particularmente en lóbulos inferiores donde se observan además imágenes de impactación mucosa bronquial, densidades centrolobulillares y focos de condensación lobulillar. En el segmento medial de lóbulo se observa también dos pequeños focos de condensación lobulillar. Estructuras vasculares mediastínicas de trayecto y calibre normales. No se observa linfonodos mediastínicos aumentados de tamaño. Corazón de tamaño normal. Pequeña calcificación en el plano de la válvula aórtica. Hernia hiatal.
IMPRESIÓN DIAGNÓSTICA: Los hallazgos descritos son compatibles con un cuadro inflamatorio infeccioso posiblemente por germen atípico. Hernia hiatal. Esclerosis calcificada de la válvula aórtica.